Hallazgos: Bocio difuso que se extiende hasta la emergencia de los tronco arteriales supra aórticos en el tórax, asociado a una lesión sólida quística en el lóbulo tiroideo derecho. Árbol traqueo bronquial principal de calibre conservado y permeable. No se observan masas pulmonares ni focos de condensación. Nódulo de 3 mm en el segmento anterior del lóbulo superior izquierdo. Nódulo calcificado de 2 mm en el segmento superior del lóbulo inferior izquierdo, de aspecto benigno. No se observa derrame pleural ni neumotórax. Aorta torácica, tronco de arteria pulmonar y tronco arteriales supra aórticos de calibre conservados y permeable. Adenopatía retro clavicular izquierda de 23 mm., existen dos adenopatías en ventana aorto pulmonar de hasta 12 mm. Se observa también un conglomerado de adenopatías en la región cervical inferior izquierda de hasta 32 mm. Corazón de tamaño normal sin derrame pericárdico.
Impresión: Bocio intratoracico, asociado a lesión sólido quística del lóbulo tiroideo derecho. Adenopatías mediastínicas y cervicales inferiores izquierdas. Nódulo pulmonar izquierdo de naturaleza indeterminada.